Tomografía computada de tórax

Hallazgos:
Árbol tráqueo-bronquial principal permeable. Grandes vasos mediastínicos de trayecto y calibre normal. Enfisema pulmonar centrilobulillar y paraseptal de predominio en lóbulos superiores. No se observan sombras de condensación ni nódulos pulmonares. No se observa derrame pleural. Linfonodos mediastínicos e hiliares de tamaño normal. Corazón de tamaño normal. No se observan lesiones del esqueleto torácico.

Impresión:
Enfisema pulmonar.